Hallazgos: Examen limitado parcialmente por hipoinsuflación y artefacto de movimiento. Tráquea y bronquios principales permeables. Leve engrosamiento bronquial difuso. No se identifican imágenes de condensación. Opacidades en vidrio esmerilado difuso de predominio central, asociado a leve engrosamiento septal liso y de las cisuras, como signos de congestión pulmonar. Bandas atelectásicas bibasales. Escasas imágenes de enfisema centrolobulillar. No se observan nódulos pulmonares mayores 5 mm. Grandes vasos mediastínicos de calibre conservado. Calcificaciones en arco aórtico, aorta descendente, arteria subclavia izquierda y en origen de arteria subclavia derecha. No se identifica derrame pleural significativo. Leve cantidad líquido pericárdico. Corazón aumentado de tamaño. Calcificaciones en vasos coronarios izquierdos. No se identifican adenopatías mediastínicas. Esqueleto torácico visibles sin lesiones infiltrativas evidentes. Cambios degenerativos en columna dorsal. Pequeña hernia hiatal por deslizamiento. Calcificaciones en el plano de la glándula mamaria derecha.
Impresión: Signos de congestión pulmonar. Leve enfisema pulmonar. Cardiomegalia y leve derrame pericárdico. Ateromatosis aortocoronaria y de vasos supraaórticos. Hernia hiatal